HALLAZGOS: Vía aérea principal permeable. Bronquiectasias cilíndricas asociadas a bandas parenquimatosas que determinan distorsión de la arquitectura, de predominio en lóbulos superiores. Múltiples focos de condensación peribroncovasculares y periféricos marginados por opacidades en vidrio esmerilado parcheadas, que comprometen todos los lóbulos pulmonares. Granulomas calcificados de hasta 4 mm bilaterales aislados, benignos. Derrame pleural derecho laminar. Tronco de la arteria pulmonar mide 34 mm de diámetro. Resto de los grandes vasos mediastínicos de trayecto y calibre normal. Corazón de tamaño normal. Leve derrame pericárdico con bolsillo anterior de hasta 7 mm. Adenopatías paratraqueales superiores e inferiores derechas y subcarinales de hasta 12 mm. Agunas adenopatías parcialmente calcificadas. No se observa lesiones óseas de aspecto agresivo.
IMPRESIÓN: Hallazgos altamente sugerentes de neumonía por COVID 19, con algunos signos de organización. Adenopatías mediastínicas, de aspecto reactivo. Derrame pleural laminar derecho. Leve derrame pericárdico. Dilatación del tronco de la arteria pulmonar, que puede estar en contexto de hipertensión pulmonar.